TC de tórax

Descripción de hallazgos:
Artefacto por movimiento, lo que degrada la calidad de la imagen. Árbol traqueobronquial principal permeable. Han aparecido nuevos focos de condensación en el segmento apical del lóbulo superior derecho y condensaciones atelectásicas en ambos segmentos posteriores de los lóbulos inferiores. Persisten las imágenes de engrosamiento linear del intersticio periférico, de predominio basal, asociadas a bronquioloectasias por tracción ya vistos en exámenes previos. Derrame pleural derecho leve y marginal izquierdo. Cardiomegalia global. No se observa derrame pericárdico. Grandes vasos mediastínicos permeables. Aumento del tronco de la arteria pulmonar, mide 32 mm. Ateromatosis coronaria, aórtica marginal y de vasos supraaórticos. No se observan adenopatías hiliares o mediastínicas. Esqueleto sin lesiones infiltrativas. Espondilosis multisegmentaria dorsal. Sonda de alimentación enteral con extremo en cuerpo gástrico. Tiroides de tamaño normal, con nódulo tiroideo izquierdo de 10 mm.

Impresión diagnóstica:
Aparición de focos de condensación bibasales y apicales derechos. Atelectasias bibasales. Signos de enfermedad pulmonar intersticial. Cardiomegalia leve. Ateromatosis coronaria, aórtica y de vasos supraaórticos.